INFORME DE TC DE TÓRAX

DESCRIPCIÓN DE HALLAZGOS:
Vía aérea principal permeable. Leve engrosamiento del intersticio axial bilateral. No se observan focos de condensación. Tenues opacidades pulmonares en vidrio esmerilado bilaterales, de distribución peribroncovascular. Fenómenos atelectásicos en los lóbulos inferiores. Derrame pleural derecho leve y laminar a izquierda. No se observa neumotórax. Grandes vasos mediastínicos de calibre conservado. Corazón de tamaño normal. Calcificaciones en arterias coronarias. Leve cantidad de líquido pericárdico asociado a discreto realce de las hojas pericárdicas. Linfonodos mediastínicos de tamaño normal.

IMPRESIÓN:
Opacidades en vidrio esmerilado bilaterales que impresionan en el contexto de edema en vías de regresión. Leve derrame pleural derecho y laminar izquierdo. Leve derrame pericárdico. Ateromatosis cálcica de arterias coronarias.